Hallazgos: Árbol traqueo-bronquial principal permeable. Pulmones adecuadamente insuflados, no se observa imágenes de condensación. Nódulos pulmonares bilaterales sólidos, el más grande de ellos ubicado en el segmento apicoposterior de lóbulo superior izquierdo (imagen 131), ha aumentado de tamaño, mide 17 mm y medía 12 mm. Los restantes nódulos sólidos bilaterales no han aumentado de tamaño. No han aparecido otros nódulos. Superficies pleurales y pericardio sin alteraciones. Corazón de tamaño normal. Grandes vasos mediastínicos de trayecto y calibre normales. No se observa linfonodos mediastínicos aumentados de tamaño. Esqueleto torácico sin lesiones traumáticas ni infiltrativas evidentes. Reservorio de quimioterapia en región pectoral derecha con catéter con extremo distal en aurícula derecha.
Impresión diagnóstica: Nódulos pulmonares bilaterales compatibles con implantes secundarios, el más grande de ellos ha aumentado de tamaño respecto a examen anterior.